Hallazgos: Árbol traqueo-bronquial principal permeable. No se observa imágenes de condensación ni nódulos sospechosos. Finas atelectasias subsegmentarias basal derecha y en el lóbulo superior izquierdo. Bandas parenquimatosas apicales y en el aspecto anterior del lóbulo superior izquierdo, sin cambios significativos y posiblemente post actínicas. Superficies pleurales y pericardio sin alteraciones. Corazón de tamaño normal. Grandes vasos mediastínicos de calibre y trayecto conservado. No se observan adenopatías mediastínicas ni axilares. Pequeño linfonodo en cadena mamaria interna izquierda de 5 mm, sin cambios significativos. Esqueleto torácico sin lesiones infiltrativas ni destructivas evidentes. Expansor mamario izquierdo.
Impresión diagnóstica: Examen sin evidencia diseminación torácica. Cambios post actínicos en el lóbulo superior izquierdo. Pequeño linfonodo en cadena interna izquierda, sin cambios respecto a estudio del 2015.